HALLAZGOS:
Tráquea y bronquios principales algo aumentado de calibre, permeables. Cánula de traqueostomía bien posicionada. Persiste la imagen de condensación de aspecto del segmento basal posterior del lóbulo inferior derecho y algunos nódulos centrolobulillares. Han aumentado las atelectasias en base pulmonar izquierda. Se ha agregado leve derrame pleural bilateral. Se ha resuelto un foco de condensación nodular del lóbulo inferior izquierdo y han disminuido las de pequeñas opacidades centrolobulillares del segmento ápico posterior de lóbulo superior derecho y língula. Bronquiectasias bilaterales, mayores en lóbulos inferiores de, persistiendo algunas de las imágenes de impactación mucosa, particularmente segmento basal posterior y superior de lóbulo inferior derecho. Engrosamiento liso de los septos de aspecto congestivo. Pericardio de sin alteraciones. Corazón de tamaño conservado. Grandes vasos del mediastino de calibre conservado. Calcificaciones en aorta, vasos coronarios y supraaórticos. No se han agregado adenopatías en mediastino Resto sin nuevos hallazgos. Vía venosa subclavia izquierda y otra yugular derecha con extremo distal en vena cava superior. Sonda central con extremo infradiafragmático.

IMPRESIÓN DIAGNÓSTICA:
Persiste la imagen de condensación basal posterior derecha y han disminuido las opacidades centrolobulillares de aspecto inflamatorio infeccioso. Aumento de las atelectasias en ambas bases pulmonares. Bronquiectasias bilaterales, persistiendo algunas imágenes de impactación mucosa en el lóbulo inferior derecho. Leve derrame pleural bilateral. Ateromatosis aortocoronario y de vasos supraaórticos.